TC de tórax
Hallazgos: Examen técnicamente adecuado, con buena opacificación de la arteria pulmonar y sus ramas. No se observan defectos de llene en el árbol arterial pulmonar compatibles con trombos. Tronco de la arteria pulmonar de 27 mm de diámetro. Cámaras cardiacas de tamaño conservado, con relación VD/VI < 1. Grandes vasos mediastínicos sin alteraciones. No se observan linfonodos mediastínicos aumentados de tamaño. Superficies pleurales y pericardio sin alteraciones. Árbol traqueo-bronquial principal permeable. Moderado de enfisema paraseptal y centrolobulillar bilateral, con algunas bullas apicales, sin cambios. Tenues áreas de vidrio esmerilado en segmentos posteriores de ambos lóbulos inferiores, junto a áreas de hipoinsuflación. No se observan imágenes de condensación ni nódulos sospechosos. Catéter subclavio con extremo en vena cava superior.
Impresión: Examen sin evidencias de tromboembolismo pulmonar. Enfisema pulmonar, sin cambios. Vidrio esmerilado en segmentos posteriores de ambos lóbulos inferiores, lnespecifico.